INFORME DE TC DE TÓRAX

HALLAZGOS:
Tráquea y bronquios fuente izquierdo permeables. Obliteración de bronquio fuente derecho y de sus ramas para el lóbulo superior derecho determinado por masa que se extiende ocupando el hilio y espacio paratraqueal derecho, mide 70 x 39 x 54 mm en sus ejes axiales principales y cefalocaudal respectivamente. La lesión descrita muestra contornos irregulares, realce heterogéneo y algunas áreas centrales de menor densidad que pueden corresponder a necrosis. Contacta el borde interno del cayado de la aorta y la rama derecha arteria pulmonar, comprime e infiltra la vena cava superior y algunas ramas de la arteria pulmonar derecha, determinando amputación de las ramas de para el lóbulo superior derecho, lóbulo medio. También se identifica amputación de algunas ramas de la vena pulmonar superior derecha. Se asocia marcado engrosamiento pleural nodular e irregular del pulmón derecho, siendo más significativo en región apical donde presenta un grosor aproximado de hasta 28 mm y contacta ampliamente los arcos costales antero laterales del segundo al quinto espacio, sin un plano de clivaje adiposo. También existen algunas áreas de mayor engrosamiento pleural nodular en base del pulmón derecho. Nódulos pulmonares espiculados de 17 y 10 mm en segmento apical del lóbulo superior derecho. Moderado enfisema pulmonar centrolobulillar y paraseptal bilateral, de predominio en lóbulos superiores. Nódulos sólidos de 6 y 8 mm en segmento basal lateral y posterior del lóbulo inferior izquierdo. No se observa derrame pleural. Corazón de tamaño normal. Calcificaciones en el plano valvular aórtico y de vasos coronarios. Arteria pulmonar de 30mm. Aorta calibre y trayecto normal, con placas de ateroma calcificadas en cayado. Troncos supraaórticos de calibre conservado, con placas ateromatosas calcificadas en su origen. Numerosas adenopatías mediastínicas: paratraqueales superiores e inferiores bilaterales de hasta 24 mm e hiliares derechas de hasta 20 mm y subcarinal de 15 mm. Pequeñas adenopatías retrocrurales y pericardio frénicas es de hasta 5 mm. También se identifican adenopatías en espacio prevascular, supraclaviculares derechas y en grupos cervicales bajos bilaterales. Múltiples lesiones hepáticas hipovasculares y nódulo suprarrenal de 15 mm a izquierda.

IMPRESIÓN:
Masa hiliar derecha de aspecto neoplásico, que infiltra e invade estructuras broncovasculares asociado a engrosamiento pleural nodular irregular, que puede corresponder a compromiso secundario. Engrosamiento septal posiblemente secundario a congestión linfática o linfangitis carcinomatosa Nódulos pulmonares espiculados de aspecto metastásico. Numerosas adenopatías hiliares y mediastínicas, retrocrurales y cervicales bajas. Lesiones hepáticas hipovasculares con el aspecto implantes secundarios. Nódulo suprarrenal izquierdo, posiblemente implante secundario. Ateromatosis aortocoronaria y de vasos supraaórticos. Moderado enfisema pulmonar.